Informe de TC de tórax

Hallazgos:
Árbol traqueo-bronquial principal permeable. Pulmones sin imágenes de condensación. Regresión de las opacidades en vidrio esmerilado del LSD. Persiste leve engrosamiento septal liso bilateral, ahora de predominio hacia los lóbulos inferiores. Atelectasias subsegmentarias en segmentos basales inferiores izquierdos. Nódulo sólido de 5 mm en el segmento basal anteromedial del LII (imagen 238), que era visible en una tomografía de octubre de 2017, de similar tamaño. Ha regresado completamente el derrame pleural bilateral. Pericardio sin alteraciones. Corazón de tamaño normal. Grandes vasos mediastínicos de trayecto y calibre normales. No se observan linfonodos mediastínicos aumentados de tamaño. Esqueleto torácico sin lesiones traumáticas ni infiltrativas evidentes. Nódulos tiroideos izquierdos, algunos de ellos calcificados, sin variaciones.

Impresión:
Nódulo pulmonar basal izquierdo indeterminado. Regresión de las opacidades en vidrio esmerilado del LSD y del derrame pleural bilateral. Nódulos tiroideos, sin variaciones. Resto sin cambios.